Informe de TC de tórax

Hallazgos:
Vía aérea principal permeable. No se observa focos de condensación. Nódulo de 3 mm en el segmento lateral del lóbulo medio (imagen 204). Pequeñas opacidades en vidrio esmerilado subpleurales en los segmentos anteriores de lóbulos superiores, inespecíficas. Derrame pleural bilateral leve, algo mayor a derecha. No se observa neumotórax. Grandes vasos mediastínicos de calibre normal. Calcificaciones en el origen de los troncos supraaórticos y aórticas. Corazón de tamaño normal, mínima cantidad de líquido pericárdico. Pequeña hernia hiatal por deslizamiento. No se observa adenopatías. Sin lesiones óseas de carácter agresivo.

Impresión diagnóstica:
Leve derrame pleural bilateral. Pequeño nódulo pulmonar del lóbulo medio, de naturaleza indeterminada Ateromatosis aórtica y supraaórtica.